TC DE TÓRAX
Antecedente: CA tiroideo. Elevado. Traquea y bronquios permeables. Parénquima pulmonar sin focos de condensación ni nódulos sospechosos. Opacidad lineal y aspecto cicatricial en LM. Superficies pleurales normales, sin derrame. Grandes vasos del mediastino de trayecto y calibre normal. Corazón de tamaño normal. Linfonodos hiliares mediastínicas sin alteraciones. No se observan adenopatías cervicales, supraclaviculares y/o axilares. No se identifican lesiones óseas. Esteatosis hepática como hallazgo incidental.
IMPRESIÓN: Examen sin hallazgos sugerentes de diseminación de su enfermedad en el tórax.